TC de tórax
Hallazgos: Árbol traqueo-bronquial principal permeable. Bronquiectasias aisladas en el segmento basal lateral del LID y el segmento anteromedial del LII. Pulmones adecuadamente insuflados, sin imágenes de condensación. Cinco nódulos sólidos de hasta 7 mm (Imagen 109) en el lóbulo inferior derecho. Dos nódulos sólidos de hasta 4 mm (Imagen 68) en el lóbulo superior derecho, uno de ellos adosado a la superficie pleural, con aspecto de linfonodo intrapulmonar. Tres nódulos sólidos de hasta 6 mm (Imagen 119) en el lóbulo inferior izquierdo. Granuloma calcificado en el lóbulo inferior derecho. Superficies pleurales y pericardio sin alteraciones. Corazón de tamaño normal. Grandes vasos mediastínicos de trayecto y calibre normales. No se observan linfonodos mediastínicos aumentados de tamaño. Esqueleto torácico sin lesiones.
Impresión diagnóstica: Nódulos pulmonares bilaterales de aspecto indeterminado. Bronquiectasias en segmentos descritos.